Descripción de hallazgos:
Traquea y bronquios principales permeables, de calibre normal. Pulmones adecuadamente insuflados, con algunas reticulaciones basales posteriores izquierdas y leve engrosamiento bronquial. No se observan focos de condensación. Linfonodos en la ventana aortopulmonar levemente aumentados de tamaño, con un diámetro menor de hasta 8 mm. No se observan adenopatías mediastínicas, hiliares, parietales ni axilares. Grandes vasos mediastínicos permeables, de calibre normal. La arteria pulmonar mide 25 mm. Corazón de tamaño normal. No se observa derrame pericárdico. No se observa derrame pleural ni neumotórax. Estructura ósea sin hallazgos de relevancia que consignar.

Impresión:
Leves cambios inflamatorios bronquiales basales izquierdos.